TC de tórax
Hallazgos: Numerosos nódulos pulmonares bilaterales de distribución al azar y de diferentes tamaños. Se compara los nódulos elegidos en examen previo. Cuatro en el lobulo inferior izquierdo , uno de 1,96 cm (medía 1,8), uno 1,65 cm (medía 1,7), uno de 2,42 cm (medía 2,7), uno de 1,83 (medía 1,9) y uno de 1,53 (medía 1,6 ). Uno en el lobulo superior derecho de 1,53 cm (media 1,53). No se aprecia variaciones significativas en los restantes nódulos. En el hemitórax derecho han aparecido engrosamientos pleurales nodulares, compatibles con metástasis, las que eran prácticamente imperceptibles en examen previo. El árbol traqueo bronquial principal se observa permeable. Las estructuras vasculares mediastínicas no presentan alteraciones. Han aparecido adenopatias paracardíacas derechas, la mayor de 14 mm, Cámaras cardiacas de tamaño normal. No se observa derrame pericárdico. No se observa derrame pleural.
Impresión: Nódulos pulmonares bilaterales compatibles con metástasis, sin variaciones significativas, Aparición de lesiones pleurales derechas y adenopatías mediastínicas paracardíacas derechas.